Tomografía computada de tórax
Hallazgos: Traquea y bronquios principales permeables. Aorta de calibre conservado al igual que los vasos supraaórticos. Placa ateromatosa calcificada a nivel del arco aórtico, no obstructiva. Arteria pulmonar y sus ramas principales de calibre conservado. Parénquima pulmonar de adecuada densidad. Se observan algunos nódulos calcificados de aspecto benigno. Nódulos tiroideos bilaterales.
Impresión: Nódulos pulmonares calcificados de aspecto benigno.